Informe de TC de tórax
Antecedentes clínicos: Neoplasia vesicular. Control. Se compara con tomografía de 26 de febrero de 2019.
Hallazgos: Persisten los numerosos nódulos pulmonares bilaterales visualizados previamente, algunos de ellos con un discreto mayor diámetro con diferencias no mayores de 1 mm. No han aparecido nuevos nódulos. No se observan focos de condensación. Superficies pleurales normales. Aorta de trayecto y calibre conservado. Arteria pulmonar de calibre normal. Corazón normal. Linfonodos hiliares y mediastínicos de tamaño normal. Esófago sin lesiones. Tiroides aumentada de tamaño y nodular. Estructura ósea sin lesiones destructivas o infiltrativas.
Impresión: Discreto aumento de tamaño de nódulos pulmonares. Se sugiere control.